Informe de TC de tórax
Descripción de hallazgos: Se obtiene contraste adecuado de la arteria pulmonar y sus ramas. El tronco de la arteria pulmonar se observa dilatado (3.5 cm). Defecto de llene en la rama del segmento anterior del lóbulo superior derecho. También se observa gran defecto de llene en la rama interlobar derecha, con extensión parcial hacia las ramas del segmento superior del lóbulo inferior derecho, ramas segmentarias del lóbulo medio y segmentarias basales del lóbulo inferior derecho. El puente coronario con arteria mamaria izquierda, se observa permeable. Defecto de llene en la vena yugular izquierda, compatible con trombo. No se observa focos de condensación. No se observa derrame pleural ni derrame pericárdico. Cámaras cardíacas aumentadas de tamaño. Asas de alambre en relación a esternotomía media.
Impresión: Tromboembolismo pulmonar en las ramas descritas. Trombo en vena yugular izquierda. Dilatación del tronco de la arteria pulmonar, lo que posiblemente traduce hipertensión pulmonar.